Antecedentes clínicos de Ca renal derecho. Se dispone de tomografía computada del 5 de marzo del 2018. Hallazgos. Tráquea y bronquios de calibre normal, permeables. Enfisema pulmonar con bulas sin cambios. Múltiples nódulos parcialmente calcificados bilaterales de distribución perilinfática y área de fibrosis en el lóbulo superior derecho concordante con silicosis, sin cambios. No han agregado lesiones nodulares pulmonares. No hay evidencias de derrame pleural. Corazón de tamaño y configuración normales. Arteria pulmonar de calibre conservado. Aorta de calibre y trayecto normales, con placa ateroma en las paredes, sin variación. Adenopatías parcialmente calcificadas en mediastino e hilios pulmonares, sin variación. No se han agregado lesiones óseas destructivas. Secuelas de fracturas costales bilaterales.
Impresión: Examen sin variación respecto del control previo.